INFORME DE TC DE TÓRAX
HALLAZGOS: Vía aérea traqueo-bronquial principal permeable. No se observa imágenes de condensación. Nódulo sólido de 3 mm en el segmento lateral del lóbulo medio (imagen 200), sin variación significativa. Dos nódulos de 4 mm en segmentos basal lateral (Imagen 241) y basal posterior (Imagen 263) del lóbulo inferior izquierdo, sin variación significativa. No se observa otros nódulos pulmonares. No se observa derrame pleural ni neumotórax. Grandes vasos mediastínicos de calibre y trayecto normales. Corazón de tamaño normal. Linfonodos mediastínicos e hiliares de tamaño normal. Esqueleto torácico sin lesiones traumáticas sin destructivas.
IMPRESIÓN: Pequeños nódulos pulmonares bilaterales de carácter indeterminado, sin variación significativa con respecto de estudio de enero 2017.